Informe de TC de tórax

Descripción de hallazgos:
Tronco de la arteria pulmonar permeable y de calibre normal, mide 27 mm de diámetro. No se observa trombos en sus ramas principales. Corazón aumentado de tamaño por crecimiento de las cámaras derechas. Aorta torácica de calibre normal. No se observan hematomas parietales ni flap de disección. Placas de ateroma calcificadas parietales en la aorta, los troncos supraaórticos y arterias coronarias. No se observan cambios inflamatorios perivasculares. Orígenes de los troncos supraaórticos, tronco celíaco, arteria mesentérica superior y arterias renales permeables. Arterias bronquiales de calibre normal. No se observa linfonodos mediastínicos mayores a 10 mm. Superficies pleurales sin alteraciones. Pericardio sin alteraciones. Árbol tráqueo-bronquial principal permeable. Secreciones a nivel de la carina. En parénquima pulmonar se observa imágenes de vidrio esmerilado, de distribución multifocal y bilateral, algunas de morfología nodular, con mayor compromiso en el lóbulo superior derecho. Leve enfisema pulmonar paraseptal y centrolobulillar. No se observa focos de condensación ni masas pulmonares. Se observa ascenso del fondo gástrico hacia el tórax compatible con hernia hiatal. Alteración difusa de la densidad ósea, con múltiples pequeñas imágenes osteolíticas de aspecto agresivo en cuerpos vertebrales, esternón y arcos costales, destacando extensa osteólisis del sexto arco costal derecho, con una fractura no desplazada y pequeño componente de partes blandas asociado. Lesiones focales hepáticas y hipovasculares principalmente en el lóbulo derecho. Pequeño quiste hepático en el segmento II. Quistes renales bilaterales. Granulomas calcificados hepáticos y linfonodo calcificado paracardíaco izquierdo.

Impresión:
Vidrio esmerilado bilateral, que, dados los antecedentes, es sugerente de hemorragia alveolar. Compromiso óseo osteolítico de tipo agresivo difuso, de aspecto secundario, con lesión principal en costilla derecha. Dilatación de cámaras cardíacas derechas. Hernia hiatal. Leve enfisema pulmonar. Ateromatosis aortocoronaria. Pequeñas lesiones focales hepáticas de naturaleza indeterminada.